Informe de TC de tórax
Hallazgos: Bronquiectasias en el segmento superior del LID. Grandes vasos mediastínicos de trayecto y calibre normal. El tronco de la pulmonar mide 25 mm. Pulmones sin imágenes de condensación. Nódulo de 6 mm en el segmento anterior del LSD. Nódulo de 5 mm en LSI. Signos de enfermedad pulmonar intersticial caracterizada por opacidades lineales irregulares periféricas y vidrio esmerilado, asociado a bronquiectasias y bronquiolectasias por tracción. Llama la atención el la presencia de vidrio esmerilado en zonas sin reticulación o evidente fibrosis y los escasos focos de panalización. En algunos cortes se observa focos de atrapamiento aéreo y a izquierda hay relativo respeto del seno costofrénico. Esta enfermedad intersticial había sido descrita el año 2006, cuyas imágenes no están disponibles. Al correlacionar los cortes inferiores con tomografía del abdomen del año 2009 el compromiso intersticial ha aumentado. No se observa derrame pleural. Linfonodos mediastínicos levemente aumentados de tamaño. Corazón de tamaño normal.
Impresión: Enfermedad pulmonar intersticial con elementos de fibrosis, con patrón de posible UIP. Una alteración de similares características puede ser causado por toxicidad medicamentosa. Bronquiectasias en el segmento superior del LID. Pequeños nódulos pulmonares de naturaleza indeterminada.